Antecedentes: Sospecha de neumopatía.
Hallazgos: Vía aérea principal permeable. No se observa condensaciones ni nódulos de aspecto sospechoso. No se observa derrame pleural. Grandes vasos mediastínicos permeables y de calibre normal. Corazón de tamaño conservado. No se observa derrame pericárdico. No se identifica adenopatías. Esqueleto torácico sin lesiones destructivas. Cálculos calcificados en el lumen vesicular. Lesión focal hepática en el segmento VII de aproximadamente 24 mm vascularizada, con densidad similar a los vasos, posiblemente corresponda a hemangioma, otra lesión similar más pequeña en el segmento VI.
Impresión: Colelitiasis.